TC de tórax
Hallazgos: Artefacto por movimiento respiratorio y adquisición en espiración, que degradan la calidad del examen. Árbol traqueo-bronquial principal permeable. Pequeños focos de condensación peribroncovasculares en los lóbulos superiores. Atelectasia de los segmentos basales de los lóbulos inferiores, mayor a izquierda, asociadas a derrame pleural bilateral de moderada cuantía. Engrosamiento septal liso bilateral y del intersticio axial. Placas pleurales calcificadas bilaterales, con compromiso de la pleura diafragmática. No se observa derrame pericárdico. Corazón de tamaño aumentado. Tronco de arteria pulmonar aumentado de diámetro, mide 34 mm. Ateromatosis aórtica. Adenopatías paraaórticas de hasta 10 mm, paratraqueales superiores derechas e inferiores bilaterales de hasta 16 mm. Pequeña adenopatía en cadena mamaria derecha de 5 mm y adenopatías hiliares bilaterales. Catéter yugular derecho con extremo distal en vena cava superior. Nódulo calcificado en el lóbulo tiroideo izquierdo. Pequeñas calcificaciones renales bilaterales. Sedimento hiperdenso en la vesícula biliar. Signos de patología degenerativa multisegmentaria en columna vertebral. Secuelas de fracturas costales derechas.
Impresión diagnóstica: Moderado derrame pleural bilateral y atelectasia parcial de los lóbulos inferiores. Focos de relleno alveolar en lóbulos superiores. Signos de edema pulmonar. Placas pleurales bilaterales compatibles con enfermedad pleural relacionada a asbesto. Cardiomegalia. Dilatación del tronco arterial pulmonar. Adenopatías mediastínicas e hiliares. Ateromatosis aórtica.